Tomografía computada de tórax
Hallazgos: Arteria pulmonar dilatada con un diámetro de 27 mm y múltiples defectos de llene endoluminales compatibles con trombos, que se extienden desde el origen de la rama derecha y comprometen las ramas lobares tanto superiores como inferiores. A izquierda el compromiso parte en la rama principal y se extiende hacia las ramas lobares inferiores principalmente. No se identifican condensaciones pulmonares. Aorta de trayecto y calibre normales. Cavidad cardiaca derecha dilatada, con un indice ventricular mayor a 1. No se observan linfonodos mediastinicos aumentados de tamaño. Tráquea y bronquios principales permeables.
Impresión diagnóstica: TEP masivo bilateral con signos de sobrecarga ventricular derecha.